Hallazgos:
Examen técnicamente adecuado, con buena opacificación de la arteria pulmonar y sus ramas. No se observan defectos de llene en el árbol arterial pulmonar compatibles con trombos. Tronco de la arteria pulmonar de 29 mm de diámetro. Cámaras cardiacas de tamaño conservado, con relación VD/VI < 1. Aorta con placas de ateroma mixtos, con superficie irregular en su porción descendente. Engrosamiento parietal de bronquios principales, lobares y segmentarios, sin cambios. Nódulos pulmonares compatibles con implantes secundarios, sin cambios. Focos de condensación bibasales y en lóbulo medio sin cambios. Leve derrame pleural bilateral mayor a izquierda, sin cambios. Adenopatías paratraqueales inferiores derechas y subcarinales de hasta 24mm, sin cambios. Adenopatías hiliares derechas con calcificaciones periféricas, sin cambios. Mínimo derrame pericárdico. Compromiso mixto del trabeculado óseo con engrosamiento cortical de la escápula izquierda, compatible con hallazgos en cintigrafía ósea, sin cambios respecto a examen anterior. Catéter venoso con extremo en la vena innominada. Moderada ascitis, sin cambios.

Impresión:
Examen sin evidencia de tromboembolismo pulmonar. Restantes hallazgos sin variaciones significativas respecto a estudio anterior: